TC de tórax

Hallazgos:
Árbol tráqueo-bronquial principal permeable. Grandes vasos mediastínicos de trayecto y calibre normal. Nódulo de 2 mm en el segmento apical del lóbulo superior derecho. Nódulo de 3 mm en el segmento lateral del lóbulo medio. Nódulo de 2 mm en el segmento basal lateral del lóbulo inferior izquierdo. No se observa derrame pleural. No se observa linfonodos mediastínicos aumentados de tamaño. Corazón de tamaño normal. Ginecomastia bilateral.

Impresión diagnóstica:
Pequeños nódulos pulmonares de naturaleza indeterminada.